TC DE TÓRAX
HALLAZGOS: Aorta torácica permeable y de calibre normal. No se observa flap de disección ni hematoma intramural. Ha desaparecido el pequeño trombo hipodenso del arco proximal visible en examen previo. Pequeñas placa de ateroma hipodensas parietales en la aorta descendente, ninguna de ellas ulcerada. Tronco arterial pulmonar y sus ramas principales permeables y de calibre normal. Corazón de tamaño normal, con aumento de las paredes de VI. No se observa derrame pericárdico. Origen de las arterias coronarias normal, con calcificaciones en CD y DA. Variante del drenaje venoso sistémico, descrita previamente. No se observa adenopatías. Catéter yugular derecho con extremo distal en vena cava superior. Sonda enteral avanzada a estómago. No se observa derrame pleural. Vía aérea principal permeable. Han aparecido focos de vidrio esmerilado parcheados peribroncovasculares y periféricos en los lóbulos superiores y lóbulo medio y un pequeño foco de relleno alveolar rodeado de vidrio esmerilado en el segmento posterior del lóbulo superior derecho. Atelectasias subsegmentarias bibasales. Sin lesiones óseas de carácter agresivo.
IMPRESIÓN: Resolución del trombo del arco aórtico. Ateromatosis aortocoronaria. Aparición de focos de vidrio esmerilado pulmonares bilaterales, que puede ser de origen inflamatorio. Resto sin cambios significativos.